Descripción de hallazgos: Vía aérea principal permeable, con leve engrosamiento de las paredes bronquiales. No se observa focos de condensación. Tenues densidades micronodulares centrolobulillares en los lóbulos superiores, pueden corresponder a bronquiolitis respiratoria en relación con hábito tabáquico. Nódulo pulmonar sólido periférico de 5 mm en el segmento superior del lóbulo inferior derecho (imagen 160). Otro nódulo sólido también periférico de 7 mm en el segmento basal lateral del lóbulo inferior derecho (imagen 248). Ambos sin cambios. Nódulo calcificado basal izquierdo, benigno. Se ha resuelto el derrame pleural. Grandes vasos mediastínicos permeables y de calibre normal. Calcificaciones parietales en la raíz aórtica. No se observa dilatación de la aorta torácica Corazón de tamaño conservado, no se observa derrame pericárdico. Calcificaciones en arterias coronarias. Glándula tiroides aumentada de tamaño, especialmente el lóbulo izquierdo. Linfonodos paraaórtico izquierdo de 9 mm, inespecífico, sin cambios y pequeños linfonodos paracardíacos derechos de hasta 6 mm, también sin variación. Algunos linfonodos hiliares izquierdos calcificados. No se observa lesiones óseas infiltrativas.
Impresión: Pequeños nódulos pulmonares derechos de naturaleza indeterminada, sin cambios. Bocio difuso. Ateromatosis aortocoronaria.